TC DE TÓRAX

HALLAZGOS:
Tráquea y bronquios permeables, de calibre conservado. Parénquima pulmonar de estructura normal, sin focos de condensación ni nódulos sospechosos. Superficies pleurales normales, sin derrame. Grandes vasos de trayecto y calibre conservado. Corazón de tamaño normal. Pericardio sin alteraciones. Linfonodos hiliares y mediastínicos de tamaño normal. No se observan adenopatías en las regiones cervicales inferiores o axilares. Tiroidectomía izquierda. Estructura ósea de aspecto normal.

IMPRESIÓN:
Examen sin hallazgos sugerentes de recidiva de su enfermedad de base .